TC de tórax

Hallazgos:
Árbol traqueobronquial permeable. Cánula de traqueostomía con extremo distal de 49 mm de la carina. Persiste el engrosamiento parietal concéntrico del tercio medio de la tráquea. Prótesis traqueoesofágica alta. Han disminuido las opacidades en vidrio esmerilado descritas en el examen previo. Nódulo calcificado en lóbulo superior derecho sin cambios. Se ha hecho evidente nódulo en vidrio esmerilado de 6 mm en el segmento posterior de lóbulo superior derecho (imagen 130). Bandas atelectásicas en ambas bases pulmonares. Superficies pleurales sin alteraciones. Dilatación de la raíz aórtica, alcanza 40 mm en la región sinusal. Restantes vasos mediastínicos permeables y de calibre normal. Corazón de tamaño conservado. Leve cantidad de derrame pericárdico. Engrosamiento parietal esofágico, de los tercios superior y medio, concéntrico, con discreto aumento de atenuación del tejido adiposo circundante, sin cambios. Adenopatía paratraqueal inferior derecha sin cambios. No se observa otras linfonodos mediastínicos aumentados de tamaño. Fractura por aplastamiento de cuerpo vertebral dorsal medio ya conocida sin cambios. Espondilosis dorsal.

Impresión:
Disminución de las opacidades en vidrio esmerilado descritas en examen previo. Nódulo en vidrio esmerilado del LSD, no visible en examen previo, de naturaleza indeterminada. Engrosamiento de tercio medio de la tráquea y del esófago proximal y medio, sin cambios respecto a estudio previo.